Tomografía computada de tórax

Hallazgos:
Tubo traqueal bien posicionado, a 28 mm de la carina. Neumotórax derecho multiloculado, sin variaciones significativas en este estudio previo. No se observa neumotórax izquierdo. Tubo pleural en ubicación basal derecha, sin relación con el neumotórax y sin cambios de posición. No se observa derrame pleural significativo. Patrón de relleno alveolar bilateral asimétricos, de mayor magnitud que en ambas bases pulmonares, Su extensión es menor que en el estudio anterior y presenta algunas áreas de respeto perilobulillar en ambas regiones basales posteriores que pueden sugerir algún grado de organización. Opacidades centrolobulillares de distribución principalmente del LSI, que se han hecho levemente mas confluentes y densas con respecto a estudio previo. Catéteres venosos centrales en vena subclavia y yugular derechas con extremos distales en vena cava superior. Corazón de tamaño normal. Derrame pericárdico leve. Ateromatosis aórtica y de arterias coronarias. Sonda enteral por esófago torácico con extremo distal a nivel del estómago. Aumento de tamaño y disminución de la densidad de glándula tiroides, sin cambios. Incidentalmente se observan signos de daño hepático crónico, esplenomegalia y ascitis, de leve mayor cuantía en estudio previo.

Impresión:
Focos de condensación multifocal bibasales, de leve menor extensión que en el estudio previo, con algunas áreas de respeto perilobulillar que pueden estar en contexto de neumonía organizada. Opacidades centrolobulillares en el LSI más confluentes que en el estudio previo. Neumotórax loculado derecho, sin cambios. Ascitis de leve mayor cuantía.